TC DE TÓRAX
HALLAZGOS: Arbol traqueo-bronquial principal permeable. Discreta disminución de tamaño de la condensación del segmento posterior del LSD respecto al estudio previo. La masa mediastínica ántero-superior derecha presenta discreta disminución de tamaño, mide 8 x 5 cm en sus diámetros transverso y anteroposterior respectivamente, con franca disminución de su componente quístico, siendo atravesada por parte del bronquio para los segmentos anterior y apical LSD a los cuales genera leve tracción y contacta parte del bronquio para el LM. Superficies pleurales sin alteraciones, no se observa derrame pleural. Leve derrame pericárdico. Corazón de tamaño normal. Relación VD/VI <1. Persiste obliteración del tronco ascendente de la arteria pulmonar derecha. Trombosis de la vena cava superior con desarrollo de circulación colateral, con shunt desde venas de la pared torácica hacia la vena hemi acigos y ácigos, venas renales y vena cava inferior. Resto de grandes vasos mediastínicos de trayecto y calibre habituales. Existe marcado aumento de tamaño de adenopatía supraclavicular izquierda la cual desplaza parcialmente tráquea y tiroides hacia la derecha y compromete estrechamente la porción distal de la vena subclavia izquierda la cual se encuentra trombosada a este nivel. La masa actualmente mide 67 x 35 mm (en examen previo medía 31 x 17 mm). Esqueleto torácico sin lesiones de carácter agresivo.
IMPRESIÓN: Marcado aumento de tamaño de adenopatía supraclavicular izquierda respecto a estudio previo con trombosis antigua de la porción distal de la vena subclavia izquierda. Discreta disminución de masa mediastínica antero-superior derecha con leve retracción de bronquios segmentarios del LSD y trombosis de la vena cava superior ya descritos en estudio previo. Discreta disminución de tamaño del foco condensación del segmento posterior del LSD. Resto sin cambios significativos.